Informe de TC de tórax
Antecedentes: Control nódulo pulmonar del lóbulo superior derecho y nódulo mediastínico. Se dispone de estudios previos para comparar, el último realizado el marzo de 2017.
Hallazgos: Árbol traqueobronquial principal permeable. Cambios cicatriciales y material de sutura en los segmentos apical y posterior del lóbulo superior derecho. Pequeño nódulo pulmonar triangular en el segmento anterior del lóbulo superior derecho (imagen 129), sin variaciones, con aspecto de linfonodo intrapulmonar. No se observa nódulos sospechosos. Banda atelectásica lingular. No se observa derrame pleural. Grandes vasos mediastínicos de calibre y trayecto conservados. Corazón de tamaño normal. Pericardio sin alteraciones. Persiste un nódulo mediastínico prevascular de 12 mm, de menor tamaño que en estudios previos. Linfonodos mediastínicos de tamaño normal. Estructura ósea sin lesiones destructivas o infiltrativas evidentes. Elementos de sutura metálica en esófago distal.
Impresión diagnóstica: Nódulo mediastínico anterior, de menor tamaño.